Informe de TC de tórax
Descripción de hallazgos: Árbol traqueo bronquial principal permeable. Áreas de atenuación en vidrio esmerilado comprometiendo ambos campos pulmonares, que se mezcla con un patrón reticular y focos de relleno alveolar en los lóbulos inferiores. Se observan algunas bronquiectasias en base pulmonar izquierda y algunas imágenes redondeadas con contenido aéreo no mayores de 10 mm de diámetro. No se observan adenopatías mediastínicas. Cámaras cardíacas de tamaño adecuado. No se observa derrame pleural ni neumotórax. Grandes vasos torácicos de conformación normal. Catéter venoso central ingresando por subclavia derecha con extremo distal en vena cava superior.
Impresión diagnóstica: Los hallazgos descritos son compatibles con neumonia por Pneumocystis jiroveci. Las imágenes reticulares y bronquiectasias por traccion de las bases pueden indicar desarrollo de fibrosis.